TC DE TÓRAX

HALLAZGOS:
Árbol traqueo-bronquial principal permeable. Tubo endotraqueal con su extremo a 12 mm de la carina. Foco de condensación en el LII de menor cuantía que en examen previo. No han aparecido nuevos focos de condensación. Atelectasias subsegmentarias en el LID. Dos nódulos pulmonares subpleurales de 5 mm en el segmento apical del LSD, sin cambios respecto a examen previo. Leve derrame pleural izquierdo, menor que en examen previo. Corazón de tamaño normal. Prótesis valvular aórtica, signos de cirugía de revascularización coronaria. Vasos mediastínicos de trayecto y calibre conservados. Ateromatosis cálcica aórtica y de sus ramas principales. Catéter venoso central subclavio izquierdo con su extremo en vena braquiocefálica izquierda. Defecto de llene hipodenso a nivel de la confluencia de las venas yugular interna y subclavia izquierdas, con aspecto de trombo. No se observan linfonodos mediastínicos aumentados de tamaño. Sonda enteral avanzada hasta el antro gástrico. Estructura ósea torácica sin alteraciones significativas.

IMPRESIÓN DIAGNÓSTICA:
Foco de condensación en el LII de menor cuantía que en examen previo. Atelectasias subsegmentarias en el LID, Nódulos pulmonares subpleurales en el LSD, sin cambios respecto a examen previo. Leve derrame pleural izquierdo, menor que en examen previo. Trombosis venosa a nivel de la confluencia de las venas yugular interna y subclavia izquierdas. De estimarse necesario se sugiere estudiar con Doppler venoso. Ateromatosis cálcica aórtica y de sus ramas principales.